TOMOGRAFÍA COMPUTADA DE TÓRAX
HALLAZGOS: Examen limitado por artefacto de movimiento. Árbol traqueo-bronquial central permeable. Con desviación traqueal a derecha. Se identifican defectos de llene compatibles con tromboembolismo pulmonar a nivel de la arteria pulmonar derecha, los segmentos basal posterior y lateral del LID, el segmento superior del LII, en el origen del segmento medial del lóbulo medio Disminución de volumen del pulmón izquierdo a expensas de los segmentos basales , identificándose una calcificación lineal gruesa a nivel del hilio ipsilateral. (No se cuenta con antecedentes quirúrgicos) Se observan opacidades irregulares difusas en vidrio esmerilado, de predominio a nivel del lóbulo medio y superior derechos. Se observa un nódulo de 4 mm en el segmento superior del LII. Atelectasia lineal parcial del segmento superior del LII. Superficies pleurales y pericardio sin alteraciones. Aumento de calibre del tronco de la arteria pulmonar, que mide hasta 32 mm. Leve aumento de tamaño cardiaco, con signos de desviación septal a izquierda. Grandes vasos mediastínicos de trayecto y calibre normales. Algunas adenopatías mediastínicas aisladas, que miden hasta 13 mm de diámetro mayor. Cambios degenerativos de la columna dorsal.
IMPRESIÓN: Signos de tromboembolismo pulmonar bilateral, con probable sobrecarga ventricular derecha. Pequeño nódulo pulmonar izquierdo, de aspecto indeterminado. Opacidades en vidrio esmerilado de predominio a derecha, que pueden corresponder a alteración de la mecánima ventilatoria o a bronquiolitis. Disminución de volumen del pulmón izquierdo a expensas de los segmentos basales y língula del LII, que puede corresponder a cambios postquirúrgicos, correlacionar con antecedentes. Atelectasia lineal parcial del segmento superior del LII. Adenopatías mediastínicas. Cambios degenerativos de la columna dorsal.